Hallazgos: Examen técnicamente adecuado, con buena opacificación de la arteria pulmonar y sus ramas. Imagen compatible con trombo a nivel de arteria pulmonar derecha que se extiende hacia el lóbulo medio. Tronco de la arteria pulmonar de 25 mm de diámetro. Relación VD/VI < 1. Grandes vasos mediastínicos sin alteraciones. No se observan linfonodos mediastínicos aumentados de tamaño. Corazón de tamaño normal. Superficies pleurales y pericardio sin alteraciones. Árbol traqueo-bronquial principal permeable. Áreas de opacidades en vidrio esmerilado a nivel da ambos lóbulos inferiores. Esqueleto torácico sin lesiones.
Impresión: Hallazgos compatibles con tromboembolismo pulmonar derecha sin signos de sobrecarga del ventrículo derecho.